TC de tórax

Hallazgos:
Prótesis valvular aórtica. Aneurisma sacular paravalvular aórtico, que mide aproximadamente 15 x 14 mm, con un cuello de 5 mm, emerge hacia posterior entre los senos de Valsalva derecho e izquierdo y se dirige hacia el plano de la válvula pulmonar, determinando compresión e inmovilidad de uno de los velos de la válvula pulmonar. A este nivel se observa un fino jet de contraste desde el aneurisma hacia el lumen del tronco arterial pulmonar. El origen de las arterias coronarias es amplio, permeable, sin relación con el aneurisma antes descrito. Aorta ascendente dilatada, mide 42 mm de diámetro. No se observa hematomas parietales ni flap de disección aórticos. Tronco de la arteria pulmonar dilatado, de 42 mm de diámetro, así como sus ramas principales, la que se encuentran permeables. Severa dilatación de aurícula y ventrículo izquierdos, con hipertrofia de las paredes de éste último. No se observa derrame pericárdico ni defectos del septo interventricular. Orígenes de los troncos supraaórticos, tronco celíaco, arteria mesentérica superior y arterias renales permeables. Línea de sutura en la aorta ascendente proximal anterior. Drenaje venoso sistémico y pulmonar normal. Árbol traqueo-bronquial principal permeable. Escaso engrosamiento septal liso en regiones basales compatible con edema intersticial, sin cambios. Atelectasias subsegmentarias bilaterales. No se observa focos de condensación ni nódulos sospechosos. Superficies pleurales sin alteraciones. No se observa linfonodos mediastínicos aumentados de tamaño. Esqueleto torácico sin lesiones traumáticas ni infiltrativas evidentes. Suturas metálicas esternales continuación, con estrecho contacto de la sexta asa con la pared del VD.

Impresión:
Aneurisma paravalvular aórtico, con signos de fístula hacia el tronco arterial pulmonar, según lo descrito. Signos de hipertensión pulmonar. Cardiomegalia de predominio izquierdo e hipertrofia ventricular izquierda.